Informe de TC de tórax
Descripción de hallazgos: Árbol traqueo-bronquial principal permeable. Pequeña imagen aérea adyacente al aspecto posterolateral derecha de la tráquea, que impresiona corresponder a un divertículo traqueal. Pulmones adecuadamente insuflados, sin imágenes de condensación. Engrosamiento septal bilateral, mayor en ápices y bases pulmonares. Nódulos poligonales subpleurales a derecha y cisurales de hasta 7mm. Nódulo sólido en el segmento anterior del lóbulo inferior derecho de 5mm. Derrame pleural bilateral de leve cuantía, mayor a derecha. Corazón de tamaño normal. Derrame pericárdico de leve cuantía. . Grandes vasos mediastínicos de trayecto y calibre normales. Adenopatías en la ventana aortopulmonar de hasta 11mm. Esqueleto torácico sin lesiones traumáticas ni infiltrativas evidentes. Tiroides de tamaño normal, con un nódulo de 6mm en el lóbulo derecho. En los cortes superiores de abdomen, incidentalmente, se observa, nódulo suprarrenal derecho de 20mm, de densidad de hasta 14 UH sin contraste. Nódulos corticales renales periféricos izquierdos de hasta 17mm.
Impresión: Edema intersticial pulmonar caracterizado por engrosamiento septal bilateral. Nódulo sólido del lóbulo inferior derecho, de naturaleza indeterminada. Derrame pleural bilateral y pericárdico, de leve cuantía. . Adenopatías mediastínicas. Nódulo suprarrenal derecho de naturaleza indeterminada. Se sugiere estudio dirigido. Nódulo tiroideo, se sugiere control ecográfico.